TC de tórax

Hallazgos:
Árbol traqueo-bronquial principal permeable. Pulmones sin imágenes de condensación. Atelectasias subsegmentarias en língula y segmento basal posterior del LII. Nódulo sólido de 4 mm en el segmento posterior del LSD (imagen 73). Superficies pleurales y pericárdica sin alteraciones. Corazón de tamaño normal. Grandes vasos mediastínicos de calibre y trayecto normales. No se observa adenopatías mediastínicas. Linfonodos hiliares pulmonares bilaterales de hasta 7 mm. Esqueleto torácico sin lesiones destructivas ni infiltrativas evidentes. Catéter venoso derecho con extremo distal insinuado en la aurícula derecha.

Impresión diagnóstica:
Pequeño nódulo pulmonar del LSD, inespecífico.